TC de tórax

Descripción de hallazgos:
Árbol traqueo-bronquial principal permeable. No se observan imágenes de condensación ni nódulos pulmonares. Superficies pleurales y pericardio sin alteraciones. Corazón de tamaño normal. Grandes vasos mediastínicos de trayecto y calibre normales. No se observa linfonodos mediastínicos aumentado de tamaño. Linfonodo paraesofágico inferior conocido, sin cambios Lesión hipodensa del cuerpo vertebral de T1, de aspecto no agresivo, sin cambios. Nódulo mamario derecho de 7 mm, sin variaciones. Pequeña hernia de Bochdalek derecha, con contenido adiposo, sin signos de complicación.

Impresión:
Examen sin evidencia de diseminación torácica de primario conocido. Resto del estudio sin cambios significativos.